TC de tórax
Hallazgos: Se logra adecuado contraste a nivel de arteria pulmonar y ramas segmentarias. No se observan defectos de llene sugerentes de trombos. Arteria pulmonar a nivel de la bifurcación de calibre normal. Cámaras cardiacas de tamaño normal, sin desviación de septo y con relación VD/VI menor a 1. Árbol tráqueo-bronquial principal permeable. Grandes vasos mediastínicos de trayecto y calibre normal. Pulmones bien insuflados. Imágenes de aspecto secuelar en el lóbulo superior e inferior derechos, e imágenes en árbol en brote en el lóbulo medio, sin cambios respecto a examen previo. No han aparecido nuevas opacidades No se observa derrame pleural. Linfonodo de 9mm en ventana aorto pulmonar, sin cambios. Catéter de quimioterapia ingresando por vena subclavia izquierda, con extremo distal en vena innominada.
Impresión: Examen negativo para tromboembolismo pulmonar. Resto del examen sin cambios significativos.